Tomografía computada de tórax
Hallazgos: Examen técnicamente adecuado, con aceptable opacificación de la arteria pulmonar. No se observa defectos de llene endoluminales en el árbol pulmonar compatibles con trombos. Tronco de la arteria pulmonar mide 23 mm de diámetro. Corazón de tamaño normal, con cámaras cardiacas de tamaño conservado, cuya relación de tamaño de VC/VI < 1. No se observa derrame pericárdico. Calcificaciones en arterias coronarias. Restantes vasos mediastínicos mediastínicos de calibre y trayecto normal. No se observa linfonodos mediastínicos aumentados de tamaño. No se observa derrame pleural ni neumotórax. Árbol traqueo bronquial principal permeable. Patrón en mosaico en ambos campos pulmonares en contexto de hipoinsuflación. Atelectasias basales bilaterales. Catéter central derecho con extremo distal en vena cava superior. Esqueleto sin lesiones destructivas.
Impresión: Examen sin evidencias de tromboembolismo pulmonar. Atelectasias bibasales. Ateromatosis coronaria.